Hallazgos: Árbol traqueo-bronquial principal permeable. No se observan imágenes de condensación ni nódulos sospechosos. Atelectasias subsegmentarias en segmento basal posterior y lateral del lóbulo inferior derecho. Superficies pleurales sin alteraciones. No se observa derrame pleural. Corazón de tamaño normal. No se identifica derrame pericárdico. Arteria subclavia derecha aberrante, de trayecto retroesofágico. Restantes grandes vasos mediastínicos de calibre y trayecto normales. Ateromatosis parcialmente calcificada de la aorta y los vasos supraaórticos. Catéter de hemodiálisis derecho con extremo distal en la aurícula derecha. No se observan linfonodos mediastínicos ni hiliares aumentados de tamaño. Esqueleto torácico sin lesiones de aspecto agresivo.
Impresión: Estudio sin hallazgos sugerentes de neoplasia en el tórax. Ateromatosis aórtica y de vasos supraaórticos. Arteria subclavia derecha aberrante.